TOMOGRAFÍA COMPUTADA DE TÓRAX

HALLAZGOS:
Árbol traqueo-bronquial principal permeable. Secreciones en el lumen del bronquio intermedio y bronquios segmentarios del lóbulo inferior derecho. Engrosamiento bilateral del intersticio axial, de predominio derecho, mayor en el lóbulo inferior. No se observa focos de condensación ni nódulos sospechosos. Atelectasia basal derecha. Derrame pleural bilateral, de leve cuantía. Burbuja de gas aislada en el espacio pleural derecho en el receso posterior. No se observa derrame pericárdico. Corazón de tamaño normal. Ateromatosis cálcica de arterias coronarias. Grandes vasos mediastínicos de trayecto y calibre normales. No se observan linfonodos mediastínicos aumentados de tamaño. Esqueleto torácico sin lesiones traumáticas ni destructivas.

IMPRESIÓN:
Derrame pleural bilateral de leve cuantía. Atelectasia basal derecha. Ateromatosis cálcica coronaria.